TC de tórax

Hallazgos:
Árbol traqueobronquial permeable. Pulmones bien insuflados, sin nódulos ni áreas de condensación. Pequeña sutura accesoria basal derecha, como variante anatómica. No se observa neumotórax ni derrame pleural. Grandes vasos mediastínicos de calibre conservado. Corazón de tamaño conservado. No se observan linfonodos mediastínicos aumentados de tamaño. Pectus excavatum, con un diámetro anteoposterior mínimo de 50 mm. Indice de Haller de 5.1.

Impresión:
Pectus excavatum según lo descrito.